Tomografía computada de tórax
Hallazgos: Vía aérea principal permeable. Nódulos de 7 mm en el segmento apical del lóbulo inferior derecho (Imagen 172). Nódulo alargado subpleural adyacente a la cisura menor de 6 mm (Imagen 142). Pequeño nódulo de 2 mm aparentemente calcificado en el segmento basal lateral del lóbulo inferior izquierdo (Imagen 216). Bandas atelectásicas basales bilaterales. Leve enfisema paraseptal y centrolobulillar más acentuado en los ápices pulmonares. Superficies pleurales lisas. No hay derrame pleural. Corazón de tamaño normal. Tenues calcificaciones de la válvula aórtica. Grandes vasos del mediastino de calibre normal, permeables. Ateromatosis aórtica cálcica, con placa mixta ulcerada en la aorta descendente, de 6 mm de profundidad, sin signos de disección. Linfonodos mediastínicos e hiliares menores de 10 mm. Focos blásticos de hasta 13 mm en las costillas 3, 4, 5 y 7 derechas, y de hasta 17 mm en las costillas 3, 5, y 7 izquierdas. Lesiones de similares características de hasta 13 mm en los cuerpos vertebrales 4, 6, 8 y 10.
Impresión diagnóstica: Nódulos pulmonares de naturaleza indeterminada. Leve enfisema pulmonar. Ateromatosis aórtica cálcica, con placa ulcerada en la aorta descendente, sin signos de disección. Lesiones blásticas y mixtas costales y vertebrales, sugerentes de implantes secundarios.